TC de tórax

Hallazgos:
Examen técnicamente adecuado con buena opacificación de la arteria pulmonar y ramas segmentarias, sin identificarse defectos de llene sugerentes de trombos. Tronco de la arteria pulmonar de calibre normal, mide 17 mm. Corazón de tamaño normal, con relación VD / VI menor a 1. Aorta y vasos supra aórticos de calibre y trayecto normales, permeables. No se observa flap de disección, formaciones aneurismáticas ni signos de sangrado activo. Superficies pleurales y pericardio sin alteraciones. No se evidencia derrame pleural. No se identifican adenopatías mediastínicas ni hiliares. Pulmones bien insuflados, sin imágenes de condensación, ni nódulos sospechosos. Esqueleto torácico sin lesiones traumáticas ni infiltrativas evidentes.

Impresión:
AngioTC de tórax sin hallazgos de significado patológico.